Tomografía computada de tórax

Antecedentes clínicos:
Cáncer de mama, evaluar respuesta a tratamiento. Se compara con examen de noviembre de 2017.

Hallazgos:
Vía aérea principal permeable. No se observa focos de condensación. Algunas bandas parenquimatosas periféricas en el lóbulo superior izquierdo, posiblemente por secuelas de tratamiento. Leve engrosamiento septal y opacidades reticulares en la periferia la base pulmonar derecha. Algunos nódulos pulmonares de distribución aleatoria, de distintos tamaños, el mayor en el segmento lateral del lóbulo medio, de 7 mm, sin variaciones significativas. Mínimo enfisema pulmonar centrolobulillar. No se observa derrame pleural. Grandes vasos mediastínicos permeables y de calibre conservado. Calcificaciones parietales aórticas y en los troncos supraaórticos. Corazón de tamaño conservado. Calcificación del anillo mitral, no se observa derrame pericárdico. Hernia hiatal, con ascenso de fondo y parte del cuerpo gástrico al tórax. Nódulo hipodenso tiroideo derecho. No se observa lesiones óseas destructivas. Signos de mastectomía izquierda.

Impresión:
Nódulos pulmonares bilaterales, estables. Mínimos cambios fibróticos pulmonares basales derechos. Hernia hiatal. Ateromatosis aórtica. Nódulo tiroideo derecho.